INFORME DE TC DE TÓRAX

HALLAZGOS:
Árbol traqueo-bronquial permeable. Engrosamiento bronquial bilateral y secreciones. Opacidades en vidrio esmerilado bilateral, las más destacadas en el lóbulo superior derecho, segmento posterior y lóbulo inferior izquierdo, segmento anteromedial, con algunas áreas de relleno alveolar. Bandas atelectásicas gruesas en el lóbulo inferior derecho. Atelectasias subsegmentarias en língula. Mínima cantidad de líquido pleural bilateral. Corazón de tamaño normal Grandes vasos mediastínicos de calibre y trayecto normales. El tronco de la arteria pulmonar mide 22 mm. No se observan linfonodos mediastínicos aumentados de tamaño. Esqueleto torácico sin lesiones de aspecto agresivo.

IMPRESIÓN DIAGNÓSTICA:
Opacidades en vidrio esmerilado y de relleno alveolar bilateral. Considerar etiología inflamatoria-infecciosa. Se sugiere controlar.